Informe de TC de tórax

Descripción de hallazgos:
Tráquea y bronquios principales permeables. Bandas parenquimatosas bibasales, asociadas a tenues opacidades reticulares corticales bilaterales, de discreta menor cuantía que en TC previa. No se observa panalización. No se observa focos de condensación. No se observa derrame pleural ni neumotórax. Corazón de tamaño conservado. No se observa derrame pericardico. Superficies pleurales sin alteraciones. Grandes vasos mediastínicos de calibre y trayecto normales. Como variante anatómica se aprecia origen de la arteria carótida común izquierda en el tronco arterial braquiocefalico (origen bovino). No se observan adenopatías mediastínicas. Nódulo tiroideo izquierdo de 10 mm. Esqueleto torácico sin alteraciones.

Impresión:
Leve fibrosis pulmonar cortical. Resto del estudio sin cambios.